TC de tórax
Descripción de hallazgos: Examen técnicamente adecuado con suficiente contraste en el tronco de arteria pulmonar y sus principales ramas. Defecto de llene en la rama segmentaria para el segmento anterior, en la rama para el segmento apical y en la rama para el segmento posterior del lóbulo superior derecho. También existe defecto de llene en una rama subsegmentaria del segmento anterior del lóbulo superior izquierdo. Tronco de la arteria pulmonar permeable, con un calibre aumentado, mide hasta 33 mm. Relación del diámetro del Ventrículo derecho/ Ventrículo izquierdo menor a 1. Corazón de tamaño normal. Superficie pericárdica sin alteraciones. Calcificaciones en el plano valvular mitral. Troncos supraaórticos de calibre y trayecto conservados. Escasa ateromatosis calcificada del tronco braquiocefálico y en el arco aórtico. Árbol traqueobronquial principal permeable. Escasas atelectasias subsegmentarias bibasales. Pulmones adecuadamente insuflados, no se observa foco de condensación ni nódulos sospechosos. Prótesis metálica del hombro izquierdo. Catéter venoso central izquierdo con su extremo distal en vena cava superior.
Impresión: Tromboembolismo pulmonar en ambos lóbulos superiores, de predominio en el lóbulo superior derecho, asociado a dilatación del tronco de la arteria pulmonar, sin signos de sobrecarga del ventrículo derecho. Atelectasias subsegmentarias bibasales. Ateromatosis aortica y de tronco braquiocefálico. Valvulopatía mitral calcificada. NOTA: Dra. [NOMBRE] (Intermedio quirúrgico) avisada de diagnostico de Tromboembolismo pulmonar.